TC DE TÓRAX
HALLAZGOS: Árbol traqueo-bronquial principal permeable. No se observa imágenes de condensación ni nódulos sospechosos. Atelectasia parcial del lóbulo inferior izquierdo, de leve mayor tamaño. Leve engrosamiento septal liso pulmonar bilateral. Ha aumentado el derrame pleural, siendo leve a derecha y moderado a izquierda, con densidad líquida. Pericardio sin alteraciones. Corazón de tamaño normal. Grandes vasos mediastínicos de trayecto y calibre normales. No se observa linfonodos mediastínicos aumentados de tamaño. Esqueleto torácico sin lesiones traumáticas ni infiltrativas evidentes. Catéter venoso derecho, con extremo en vena cava superior. Tiroides aumentada de tamaño, con nódulos hipodensos a derecha.
IMPRESIÓN: Derrame pleural de mayor cuantía, moderado a izquierda. Atelectasia del lóbulo inferior izquierdo. Algunos signos de edema pulmonar. Bocio nodular.